INFORME DE TC DE TÓRAX
HALLAZGOS: Árbol tráqueo-bronquial principal permeable. Grandes vasos mediastínicos de trayecto y calibre normal. Pulmones bien insuflados, sin sombras de condensación. En el lóbulo medio derecho, se observan opacidades en vidrio esmerilado asociado a la presencia de nódulos centrilobulillares, algunos con configuración de árbol en brote. Granulomas calcificados en segmento ápico posterior, no mayores de 3 mm. No se observa derrame pleural. No se observa linfonodos mediastínicos aumentados de tamaño. Corazón de tamaño normal. Hernia hiatal por deslizamiento.
IMPRESIÓN DIAGNÓSTICA: Control de Ca. de Vejiga, sin signos de diseminación torácica de su enfermedad. Los hallazgos descritos en lóbulo medio derecho impresionan corresponder a cuadro de origen infeccioso. Granulomas calcificados a izquierda, de aspecto benigno. Hernia hiatal por deslizamiento